INFORME DE TC DE TÓRAX
HALLAZGOS: Tubo traqueal a aproximadamente 30 mm de la carina. Árbol traqueo-bronquial principal permeable. Atelectasia casi completa del lóbulo medio, parcial de língula y de ambos lóbulos inferiores. En el segmento apical del lóbulo superior izquierdo, se observa un nódulo de 3 mm, inespecífico. Superficies pleurales y pericardio sin alteraciones. Corazón de tamaño aumentado Grandes vasos mediastínicos de trayecto y calibre normales. El tronco de la arteria pulmonar mide 27 mm. La aorta ascendente, mide 35 mm. No se observan linfonodos mediastínicos aumentados de tamaño. Linfonodo calcificado paratraqueal bajo derecho, posiblemente reflejando enfermedad granulomatosa previa Esqueleto torácico sin lesiones traumáticas ni infiltrativas evidentes.
IMPRESIÓN: Atelectasia segmentaria bilaterales. Nódulo pulmonar izquierdo, inespecífico. Cardiomegalia